Informe de TC de tórax

Descripción de hallazgos:
Control por sospecha de desplazamiento de drenajes, Obs sepsis de foco abdominal. Se compara con examen del 5 de diciembre de 2019. Hallazgos. Traqueostomía bien posicionada. Secreciones en el bronquio fuente izquierdo. Ha disminuido el derrame pleural derecho, actualmente leve. No se observa derrame pleural a izquierda. Enfisema paraseptal sustancial y centrolobulillar moderado. Han aparecido pequeños focos periféricos de relleno alveolar en el segmento anterior del lóbulo superior izquierdo y algunas densidades centrolobulillares en el segmento basal posterior del lóbulo inferior izquierdo. Tiroides aumentada de tamaño. Persiste trombo central y dilatación de la vena yugular interna izquierda, cefálico al catéter. Grandes vasos del mediastino permeables. También persiste de trombo parcial adosado a la pared de la vena cava superior. Extensas calcificaciones parietales aórticas y en troncos supraaórticos. Corazón de tamaño normal. Prótesis valvular mitral. Extensas calcificaciones en arterias coronarias. No se observa derrame pericárdico. Electrodos epicárdicos. No se identificaron adenopatías. Hernia hiatal por deslizamiento. Sonda enteral avanzada a abdomen. Catéteres centrales periféricos bilaterales y central yugular interno izquierdo con extremos en vena cava superior. No se observa lesiones óseas de carácter destructivo. Alambres de esternotomía continuos. Secuelas de fracturas costales anteriores bilaterales. Aumento de volumen y densidad de las partes blandas adyacentes al aspecto anterior de la esternotomía, de hasta 8 mm de espesor.

Impresión:
Aparición de pequeños focos de relleno alveolar en el lóbulo superior izquierdo y nódulos centrolobulillares en el lóbulo inferior izquierdo, que puede ser de origen inflamatorio - infeccioso. Significativa disminución del derrame pleural derecho. Trombosis de aspecto agudo en vena yugular interna izquierda y trombosis parcial de vena cava superior, sin cambios. Resto sin variaciones.